Informe de TC de tórax

Descripción de hallazgos:
Examen limitado parcialmente por artefacto de movimiento respiratorio y adquisición en espiración. Patrón de atenuación en mosaico, que puede estar dado por la hipoinsuflación pulmonar. Nódulos pulmonares de tamaño variable y distribución aleatoria, presentes en todos los lóbulos, sólidos, el mayor de 13 mm en el segmento basal lateral del lóbulo inferior derecho (215). No se observa derrame pleural. Nódulo con densidad partes blandas extrapleural en relación al octavo arco costal posterior derecho. Corazón de tamaño normal. No se identifica derrame pericárdico. Grandes vasos mediastínicos de calibre conservado y permeables. Adenopatías hiliares bilaterales, la mayor a derecha de 13 mm. Adenopatía axilar derecha de 22 mm. No se observan adenopatías en cadenas mamarias internas. Masa polilobulada de aspecto neoplásico en el cuadrante inferior externo de la mama derecha, de aproximadamente 36 x 27 mm en sus diámetros máximos, asociada a engrosamiento cutáneo nodular extenso y lesión satélite de 21 x 18 mm en el cuadrante superior externo ipsilateral. Lesiones óseas mixtas de aspecto agresivo difusas en todo el esqueleto torácico y en porciones visibles del esqueleto facial, con fracturas costales múltiples bilaterales y vertebrales y leve pérdida del alineamiento del muro posterior de T12 hacia el canal raquídeo.

Impresión diagnóstica:
Masa de aspecto neoplásico de la mama derecha, según lo descrito. Nódulos pulmonares bilaterales, adenopatías hiliares y axilar derecha y lesiones óseas mixtas difusas, de aspecto secundario.